Tomografía computada de tórax
Hallazgos: Tráquea y bronquios principales permeables. Engrosamiento bronquial. Opacidades de relleno alveolar parcheadas de bordes irregulares de distribución peribroncovascular y subpleural en lóbulo inferior derecho y segmento lateral del lóbulo medio, asociadas a leve engrosamiento septal y leve dilatación bronquiolar, no presentes en estudio previo. Moderado derrame pleural izquierdo cuya morfología no respeta las zonas dependientes. Atelectasia parcial del pulmón izquierdo, en el parénquima evaluable presenta extensas condensaciones, también con dilatación bronquiolar y engrosamiento septal. Nódulo pulmonar calcificado en el lóbulo inferior derecho. Corazón de tamaño levemente aumentado. Calcificación en el anillo mitral. Pericardio sin alteraciones. Grandes vasos mediastínicos de trayecto y calibre normales. Ateromatosis calcificada aórtica, subclavia derecha y tronco braquiocefálico. No se observa linfonodos mediastínicos mayores de 10 mm. No se identifica lesiones óseas traumáticas ni infiltrativas. Espondilosis dorsal.
Impresión diagnóstica: Compromiso alveolar bilateral de predominio izquierdo, que por sus características pudiera corresponder a neumonía organizada. Moderado derrame pleural izquierdo organizado. Ateromatosis aórtica y de vasos supraórticos.